Informe de TC de tórax
Descripción de hallazgos: Disminución de volumen, atelectasia cicatricial y bronquioectasias del lóbulo inferior izquierdo, no presentan variaciones. No se observa aparición de focos de condensación. En el pulmón derecho no se visualizan cambios en las bronquiectasias y engrosamiento bronquial difuso visibles. No han aparecido focos de condensación. No se observa derrame pleural. Desviación del mediastno al lado izquierdo. No observo adenopatías hiliares o mediastínicas. El corazón sin variaciones. Nódulo tiroídeo izquierdo de 8 mm.
Impresión: Secuela de adenovirus. Bronquiectasias bilaterales. Signos de bronquiolitis constrictiva. No se observan hallazgos sugerentes de neumonia.